TC de tórax
Hallazgos: Ascenso diafragmático derecho. Árbol traqueo-bronquial principal permeable. Bronquiolectasia aislada en el segmento apical del lóbulo superior derecho. No se observa foco de condensación ni nódulos sospechosos. Atelectasia de los segmentos basales de lóbulo inferior derecho y del segmento basal posterior izquierdo. Leve derrame pleural derecho, con densidad de agua. No se observa derrame pleural izquierdo. Corazón de tamaño normal. Calcificaciones coronarias. Grandes vasos mediastínicos de trayecto y calibre conservados. Mínimas placas de ateroma calcificadas en el arco aórtico. Imagen lineal excéntrica hipodensa en la vena yugular interna derecha. No se observa adenopatías mediastínicas. Linfonodo mamario interno derecho de 5 mm, inespecífico. En esqueleto torácico no se aprecian lesiones óseas traumáticas ni destructivas. Catéter venoso central derecho con extremo distal en vena cava superior. Sonda enteral con extremo distal en abdomen.
Impresión diagnóstica: Atelectasias bibasales. Leve derrame pleural derecho. Imagen hipodensa en el lumen venoso yugular interno derecho, que puede corresponder a artefacto o a un pequeño trombo, que puede ser mejor caracterizado con ultrasonido.